TC de tórax
Descripción de hallazgos: Árbol traqueobronquial principal permeable. No se observa imágenes de condensación. Atelectasias subsegmentarias bibasales y en la língula (imagen 137). Nódulo de 6 mm en segmento anterior del lóbulo superior izquierdo. No se observa derrame pleural. Severo derrame pericárdico. Corazón levemente aumentado de tamaño. Grandes vasos mediastínicos de trayecto y calibre normales. Ateromatosis cálcica en aorta descendente y vasos supraaórticos. No se observa linfonodos mediastínicos aumentados de tamaño. Esqueleto torácico sin lesiones traumáticas ni destructivas. Tiroides heterogénea y aumentada de tamaño.
Impresión diagnóstica: Severo derrame pericárdico. Cardiomegalia leve. Nódulo pulmonar izquierdo de naturaleza indeterminada. Ateromatosis aórtica y de vasos supraaórticos. Tiroides heterogénea y aumentada de tamaño.